INFORME DE TC DE TÓRAX
HALLAZGOS: Árbol traqueo-bronquial principal permeable. No se identifican focos de condensación ni nódulos sospechosos. Superficies pleurales y pericardio sin alteraciones. Corazón de tamaño normal. Grandes vasos mediastínicos de trayecto y calibre normales. El tronco de la arteria pulmonar mide 24 mm. No se observan linfonodos mediastínicos aumentados de tamaño. Linfonodos axilares y retropectorales izquierdos, de hasta 15 mm de diámetro mayor, de menor tamaño que en estudio previo. Esqueleto torácico sin lesiones traumáticas ni infiltrativas evidentes. Nefrolitiasis bilateral.
IMPRESIÓN DIAGNÓSTICA: Linfonodos axilares y retropectorales izquierdos aumentados de tamaño, inespecíficos.